INFORME DE TC DE TÓRAX

HALLAZGOS:
Árbol traqueo-bronquial principal permeable. Engrosamiento difuso de las paredes bronquiales. No se observa imágenes de condensación ni nódulos sospechosos. Banda atelectásica en el lóbulo superior izquierdo anterior y en el lóbulo medio. Pequeñas impactaciones mucosas de la vía aérea distal de los lóbulos superiores. Superficies pleurales y pericardio sin alteraciones. Corazón de tamaño normal. Grandes vasos mediastínicos de trayecto y calibre normales. Ateromatosis calcificada aortocoronaria. No se observa linfonodos mediastínicos aumentados de tamaño. Espondilosis dorsal. No se observa lesiones óseas destructivas. Gran hernia hiatal por deslizamiento, con ascenso del fondo y parte del cuerpo gástrico hacia el tórax. Granulomas hepáticos calcificados. Quistes parapiélicos bilaterales.

IMPRESIÓN DIAGNÓSTICA:
Hernia hiatal. Ateromatosis calcificada aorto-coronaria.